Informe de TC de tórax
ANTECEDENTES CLINICOS: Ca pulmonar operado hace 3 años. HALLAZOGS. Lobectomía superior izquierda. No se observa signos de recidiva a nivel del muñón. Nódulo en vidrio esmerilado en el segmento posterior del lóbulo superior derecho, sin variaciones (8-10 mm). Imagen quistica de pared fina en el segmento anterior del lobulo superior derecho sin cambios. No se observa adenopatías mediastínicas. Aorta y arteria pulmonar de calibre normal. Corazón de tamaño normal, no observo derrame pericárdico. Clip de marcación en la glandula mamaria derecha. Ha desaparecido el aumento de partes blandas visible en esta mama en examen previo.
Impresión diagnóstica: Control Ca pulmonar, sin evidencias de recidiva. Nodulo en vidrio esmerilado estable en tamaño.